Tomografía computada de tórax
Hallazgos: Árbol traqueo bronquial permeable. Bronquiectasias varicosas y bronquielectasias en lóbulo superior derecho y medio, junto a engrosamiento de las paredes bronquiales. Múltiples bandas atelectásicas cicatriciales a nivel de ambos lóbulos superiores y medio, que generan fenómenos retractiles del parénquima y disminución de volumen pulmonar. Retículo intralobulillar y leve engrosamiento septal, difuso, de predominio periférico y en lóbulos superiores. Leve enfisema paraseptal en ápice izquierdo. En comparación a estudio previo han disminuido significativamente las áreas de consolidación, algunas de las cuales en el presente control se ven representada por cambios fibróticos ya descritos, especialmente en los lóbulos superiores. Hojas pleurales y pericardio normales. Grandes vasos de trayecto y calibre conservados. Ateromatosis cálcica de vasos supraaórticos y aorta descendente. No se observan adenopatías mediastínicas aumentadas de tamaño. Espondilosis de columna dorsal. Lóbulo tiroideo derecho aumentado de tamaño. No se observa lesiones traumáticas ni infiltrativas evidentes.
Impresión: Significativa regresión de los focos de consolidación, hay algunos cambios fibróticos de predominio en lóbulos superiores. La evolución es sugerente de neumonía organizada. Enfisema pulmonar leve. Ateromatosis de vasos supraaórticos y aorta. Bocio.